Hallazgos: Árbol tráqueo-bronquial principal permeable. Opacidades reticulares bilaterales de predominio periférico y hacia los lóbulos inferiores, más acentuado en el lado derecho, asociadas a escaso vidrio esmerilado y bronquiectasias y bronquiolectasias por tracción. No se observa panalización. Nódulos de 2 mm en el segmento posterior del lóbulo superior derecho yuxtacisural (imagen 132) y de 2 mm en el segmento lingular superior del lóbulo superior izquierdo (imagen 180). No se observa nódulos sospechosos. Nódulos calcificados de hasta 5 mm en ambos pulmones, benignos. Escaso enfisema centro-lobulillar y paraseptal. No se observa focos de condensación. No se observa derrame pleural ni neumotórax. Corazón de tamaño normal. No se observa derrame pericárdico. Grandes vasos mediastínicos de trayecto y calibre conservados. Leve ateromatosis calcificada aórtica. Adenopatía subaórtica de 11 mm. No se observa otros linfonodos mediastínicos o hiliares mayores de 10 mm. Esqueleto torácico sin evidencias de lesiones traumáticas ni destructivas. Pequeñas lesiones focales hepáticas hipodensas de aspecto quístico, la mayor de 12 mm en el segmento IV a. Quistes renales izquierdos de hasta 36 mm.
Impresión: Enfermedad pulmonar difusa con elementos de fibrosis, con patrón de posible UIP. Leve enfisema pulmonar. Pequeños nódulos pulmonares bilaterales, inespecíficos. Adenopatía subaórtica. Ateromatosis aórtica.